HALLAZGOS: Árbol traqueo bronquial principal permeable. Grandes vasos mediastínicos de trayecto y calibre normal. Ateromatosis cálcica aorto torácica. Pulmones adecuadamente insuflados con imágenes de condensación bilateral bibasal, asociado a vidrio esmerilado difuso que compromete ambos campos pulmonares de manera parcheada. Leve enfisema paraseptal. Atelectasias subsegmentarias bilaterales bibasales. No se observan linfonodos mediastínicos ni hiliares aumentados de tamaño. Leve derrame pleural bilateral. Corazón de tamaño normal.
IMPRESIÓN: Leve derrame pleural bilateral, asociado a focos de condensación bilaterales bibasales, probablemente secundarios a atelectasia pasiva. Patrón de atenuación en vidrio esmerilado difuso inespecífico.